TC de tórax

Descripción de hallazgos:
El conglomerado adenopático paratraqueal derecho con componente necrótico ha aumentado significativamente de tamaño, actualmente mide 67 mm x 54mm en sus ejes transversos máximos (vs 55 mm por 38 mm en estudio previo). Comprime la pared lateral de la tráquea, esófago y el cayado de la vena ácigos, sin demostrar plano de clivaje con la pared de la tráquea y esófago. También se observa aumento de tamaño la mayoría de las restantes adenopatías necróticas, actualmente en hilio derecho miden 26 mm (antes 20 mm). Se ha agregado derrame pleural bilateral de leve cuantía con componente intracisural y de mayor cuantía a derecha, donde se aprecian algunos contornos convexos y discreto realce de la pleura, lo que sugiere loculación. Atelectasia en ambos lóbulos inferiores, a izquierda compromete prácticamente casi la totalidad del lóbulo. Los nódulos pulmonares descritos en estudio previo no muestran cambios significativos. No han aparecido nuevos nódulos pulmonares. Ateromatosis mixta aórtica, con algunas placas ulceradas sin cambios. Corazón de tamaño conservado. No han aparecido lesiones óseas destructivas. Catéter venoso central de inserción periférica y yugular derechos con extremo en aurícula derecha y vena cava superior respectivamente. Tubo traqueal bien posicionado. Sonda enteral avanzada al abdomen. Resto sin nuevos hallazgos.

Impresión:
Masa - conglomerado de adenopatías mediastínica derecha de aspecto neoplásico, que ha aumentado de tamaño respecto a estudio previo. También han aumentado de tamaño las adenopatías. Ha aparecido derrame pleural bilateral , con signos sugerentes de loculación a derecha. Atelectasia de ambos lóbulos inferiores.